Tomografía computada de tórax
Descripción de hallazgos: Vía aérea principal permeable con algunas secreciones en la tráquea. Tubo endotraqueal con extremo distal a 11 mm de la carina. Pulmones poco insuflados. Foco de condensación de predominio en segmento basal posterior derecho, asociado a nódulos centrolobulillares con morfología de árbol en brote en los segmentos basales del LID. Bandas pleuroparenquimatosas en lóbulos pulmonares derechos y língula, que podrían ser de origen secuelar. No identifico nódulos sospechosos. No se observa derrame pleural ni neumotórax. Corazón de tamaño normal, sin derrame pericárdico significativo. Grandes vasos mediastínicos de trayecto y calibre normales. No se observan linfonodos mediastínicos aumentados de tamaño. No se identifica lesiones óseas traumáticas ni destructivas. Catéter doble lumen subclavio izquierdo y catéter venoso central de inserción periférica con extremos distales en atrio derecho. Sonda de alimentación cursando través del esófago con extremo distal en antro gástrico. Fracturas antiguas de arcos costales anteriores.
Impresión: Focos de condensación y bronquiolitis en lóbulo inferior derecho, considerar etiología infecciosa versus aspirativa. Tubo endotraqueal desplazado a caudal.